INFORME DE TC DE TÓRAX
HALLAZGOS: Árbol traqueo-bronquial principal permeable. Leve engrosamiento septal liso bilateral. No se observan focos de condensación ni nódulos sospechosos. Leve derrame pleural bilateral, mayor a derecha. No se observa neumotórax. Corazón de tamaño normal. Leve derrame pericárdico. Grandes vasos mediastínicos de trayecto y calibre normales. Mínima ateromatosis cálcica del arco aórtico. Linfonodos mediastínicos menores de 10 mm. Tornillo en cabeza humeral derecha. No se observa lesiones óseas de aspecto agresivo. Nódulos hipodensos tiroideos bilaterales. Hígado de contornos nodulares y ensanchamiento de las cisuras.
IMPRESIÓN: Signo de edema pulmonar. Leve derrame pleural bilateral y mínimo derrrame pericárdico. Ateromatosis aórtica. Nódulos tiroideos. Cirrosis hepática.